Tomografía computada de tórax

Hallazgos:
Se obtiene contraste adecuado de la arteria pulmonar y sus ramas. Importantes artefactos de movimiento en las bases pulmonares. No se identifica defectos de llene sugerentes de trombo. El tronco de la arteria pulmonar se observa de calibre normal. Relación ventrículo derecho - ventrículo izquierdo menor a 1. Moderado derrame pericárdico. Calcificaciones en arteria coronarias. No se observa focos de condensación. Derrame pleural laminar a izquierda. Pequeñas bandas atelectásicas en el lóbulo inferior derecho en relación a gruesos osteofitos de vértebras dorsales.

Impresión:
Examen negativo para tromboembolismo pulmonar. Derrame pericárdico de leve a moderada cuantía.